TC DE TÓRAX

DESCRIPCIÓN DE HALLAZGOS:
Vía aérea principal permeable. Engrosamiento bronquial bilateral. No se observa focos de condensación. Atelectasias en banda bilaterales. Los nódulos pulmonares de distribución aleatoria que se controlan no han variado significativamente en número ni tamaño, los mayores miden 8 mm en los segmentos basal posterior del lóbulo inferior derecho (imagen 184) y apicoposterior del lóbulo superior izquierdo (imagen 83). Persisten bandas retráctiles en el segmento lateral del lóbulo medio, con imagen seudonodular en relación de ellas, que está estable en tamaño pero ha disminuido de densidad. No se observa derrame pleural. Superficie pleural lisa. Grandes vasos mediastínicos de calibre conservado. Corazón de tamaño normal. No se observa derrame pericárdico. Linfonodos mediastínicos paratraqueales inferiores bilaterales, subaórticos y subcarinales e hiliares derechos aumentados de tamaño hasta 18 mm, aunque de la mayoría ha disminuido respecto de examen previo levemente. Secuelas de fracturas costales bilaterales.

IMPRESIÓN DIAGNÓSTICA:
Nódulos pulmonares bilaterales estables en tamaño. Leve disminución de tamaño de adenopatías mediastínicas bilaterales e hiliares derechas.